Hallazgos: Tráquea y bronquios principales permeables. Engrosamiento difuso de las paredes bronquiales de predominio en lóbulos inferiores y LM de aspecto inflamatorio, asociado a imágenes de impactación mucosa bronquial y focos centrolobulillares de bronquiolitis en estos mismos segmentos. No se demostró adenopatías mediastínicas, corazón de tamaño normal. arteria pulmonar se encuentra dilatada a 35 mm. Hay calcificaciones en la raíz aórtica, el arco y segmento descendente de la aorta torácica. Marcapasos en pared torácica superior izquierda, electrodo a nivel de región apical del VD. No observo alteraciones tomográficas del esófago torácico.
Impresión diagnóstica: Sin evidencia de diseminación torácica de primario conocido. Extensos focos de bronquiolitis y cambios inflamatorios de la vía aérea en lóbulos inferiores y LM.